DESCRIPCIÓN DE HALLAZGOS:
La glándula tiroides se observa aumentada de volumen particularmente a expensas de su lóbulo izquierdo el cual presenta una estructura heterogénea con calcificaciones irregulares. Desde él se origina una gran formación poliquística de aproximadamente 11 cm de diámetro de paredes gruesas y algunos de ellos con componente de partes blandas en su espesor. No se observa extensión intra mediastínica del bocio. La tráquea cervical se observa parcialmente comprimida por la glándula tiroidea alcanzando un diámetro máximo de 1 cm. La vena yugular izquierda esta completamente comprimida por el aumento de volumen de tiroides. Las estructuras vasculares mediastínicas no presentan alteraciones salvo algunas placas calcificadas en las paredes aórticas. Varios linfonodos mediastínicos paratraqueales y algunos pre vasculares, los mayores de aproximadamente 15 mm de diámetro, algunos de ellos calcificados. Adenopatias hiliares bilaterales. Corazón de tamaño normal. Calcificaciones en arterias coronarias. Nódulo de 4 mm de diámetro en el segmento apical del lóbulo superior derecho. Nódulo de 4 mm en el segmento ápico posterior del lóbulo superior izquierdo. Nódulo de 4 mm de diámetro en el segmento anterior del lóbulo superior derecho. Nódulo de 6 mm de diámetro en el segmento lateral del lóbulo medio. Nódulo de 3 mm de diámetro en el segmento medial del lóbulo medio. Nódulo de 5 mm de diámetro en el segmento basal lateral del lóbulo derecho. Nódulo de 3,5 mm de diámetro en el segmento basal lateral del lóbulo inferior derecho. Nódulo de 5 mm de diámetro en el segmento superior del lóbulo inferior derecho.

IMPRESIÓN:
Bocio multinodular con extensión pre esternal, sin componente intratorácico. Numerosos nódulos pulmonares de naturaleza indeterminada. Adenopatías hiliares y mediastínicas.